Hallazgos: Árbol tráqueo-bronquial principal permeable. Como variante anatómica existe un bronquio traqueal derecho. Grandes vasos mediastínicos de trayecto y calibre normal. Pulmones bien insuflados, sin sombras de condensación ni nódulos. No se observa derrame pleural. No se observa linfonodos mediastínicos aumentados de tamaño. Corazón de tamaño normal. Pequeña imagen alargada ovoidea hipodensa, adyacente a la pared lateral del ventrículo izquierdo de 30 por 8 mm, posiblemente un quiste pericárdico.